DESCRIPCIÓN DE HALLAZGOS:
Árbol traqueo-bronquial principal permeable. Leve engrosamiento de las paredes bronquiales bilateral. No se observa focos de condensación. Pequeña imagen quística de 5 mm en el lóbulo superior derecho. Nódulos de 3 mm en segmento lateral del lóbulo medio y de 2 mm en el segmento basal lateral del lóbulo inferior izquierdo. En el segmento ápico-posterior del lóbulo superior izquierdo se observan densidades lineales y un nódulo calcificado de 6 mm asociado a algunos signos de disminución de volumen y engrosamiento pleural apical bilateral, de aspecto cicatricial. No se observa derrame pleural ni pericárdico. Grandes vasos mediastínicos de trayecto y calibre normales. Calcificaciones parietales del arco aórtico y arteria coronaria izquierda. No se observan linfonodos mediastínicos aumentados de tamaño. Fractura costales anteriores bilaterales de aspecto antiguo.

IMPRESIÓN DIAGNÓSTICA:
Pequeños nódulos pulmonares bilaterales de naturaleza indeterminada. Ateromatosis aorto-coronaria.